Hallazgos: Vía aérea principal permeable. No se observa focos de condensación ni nódulos pulmonares de carácter sospechoso. Nódulos calcificados en el pulmón derecho, benignos. Bandas atelectásicas bibasales. Grandes vasos mediastínicos de calibre conservado. Calcificaciones parietales aórticas que comprometen la raíz, arco y aorta descendente, sin placas significativas en la aorta ascendente tubular. Corazón de tamaño conservado. Calcificaciones de la válvula aórtica, en el anillo mitral y músculos papilares. Extensas calcificaciones en arterias coronarias. Muy pequeña hernia hiatal por deslizamiento. Linfonodos mediastínicos paratraqueales inferiores derechos, subaórticos y paracardíacos derechos aumentados de tamaño hasta 11 mm. Algunos linfonodos calcificados subcarinales. No se observa lesiones óseas de carácter agresivo. La distancia mínima entre el pericardio y la tabla interna del esternón es de 13 mm, medido a nivel de la apófisis xifoides. Calcificaciones mamarias lineales bilaterales, posiblemente vasculares. Cálculos calcificados en el lumen vesicular. Hígado de bordes romos, con aumento de tamaño del lóbulo caudado.
Impresión diagnóstica: Ateromatosis aortocoronaria. Signos de valvulopatía aórtica. Adenopatías mediastínicas. Signos de daño hepático crónico. Colelitiasis.